TC de tórax

Hallazgos:
Leve artefacto de movimiento. Vía aérea principal permeable. Engrosamiento de paredes bronquiales, especialmente en lóbulos inferiores y fenómenos de impactación mucosa bilaterales. No se observa imágenes de condensación. Tenue opacidad en vidrio esmerilado peribroncovascular en el segmento posterior del lóbulo superior derecho. Atelectasias subsegmentarias en lóbulos inferiores. Dos nódulos pulmonares izquierdos subpleurales de hasta 4 mm y pequeñas opacidades nodulares menores de 2 mm en la periferia de los lóbulos superiores. Nódulo calcificado de 9 mm en el segmento basal posterior del lóbulo inferior derecho, benigno. No se observa derrame pleural ni neumotórax. Aorta con calcificaciones parietales, la porción ascendente aumentada de calibre hasta 38 mm. Dilatación focal sacular en la región del istmo aórtico. Tronco de la arteria pulmonar aumentado de calibre 35 mm. Corazón de tamaño conservado. Calcificaciones en arterias coronarias. Linfonodos mediastinicos de tamaño normal. Imagen nodular de 9 mm, 15 UH en glándula suprarrenal izquierda.

Impresión:
Signos inflamatorios bronquiales. Pequeño foco en vidrio esmerilado en el lóbulo superior derecho, probablemente de naturaleza inflamatoria. Aumento de calibre de la arteria pulmonar, que puede traducir hipertensión pulmonar. Ateromatosis cálcica aórtica y de arterias coronarias. Dilatación focal del istmo aórtico.